TC de tórax
Hallazgos: Artefactos de movimiento respiratorio que degradan la calidad de la imagen. Árbol tráqueo-bronquial principal permeable. Derrame pleural bilateral moderado asociado a atelectasia casi completa del LID y de gran parte de del LII, este último con una imagen ovalada de densidad líquida de 13 mm, con una pequeña burbuja de gas en su interior. Nódulo de 8mm en el segmento basal anteromedial del lóbulo inferior izquierdo. Nódulo en vidrio esmerilado de 8mm (imagen 43) en el segmento apicoposterior del lóbulo superior izquierdo. Densidades irregulares y en vidrio esmerilado en los vértices pulmonares de aspecto residual. Corazón de tamaño normal. Grandes vasos mediastínicos de trayecto normal. El tronco de la arteria pulmonar mide 29 mm de diámetro. No se observan linfonodos mediastínicos aumentados de tamaño. Esqueleto torácico sin lesiones óseas infiltrativas evidentes. Sonda enteral con su extremo distal infradiafragmático. Calcificaciones gruesas en región mamaria derecha.
Impresión: Derrame pleural bilateral moderado asociado a atelectasias basales. La imagen descrita en la base pulmonar izquierda podría corresponder a derrame o a una pequeña área de necrosis. Se sugiere controlar. Nódulo del lóbulo inferior izquierdo de naturaleza indeterminada. Nódulo en vidrio esmerilado en el lóbulo superior izquierdo. Se sugiere control en 3 meses.